Hallazgos:
Vía aérea central permeable. Engrosamiento difuso de paredes bronquiales con pequeñas bronquiectasias cilíndricas y tapones mucosos subsegmentarios. Enfisema destructivo avanzado. No se observa focos de condensación. Lesión cavitada de bordes gruesos algo irregulares y con tabiques en su interior en el segmento apicoposterior del LSI, mide 37 x 19 x 30 mm en ejes anteroposterior, transverso y céfalocaudal, contacta la pleura a posterior y presenta una porción nodular anterior adyacente de 11 x 8 mm. Se asocia a bandas parenquimatosas fibro-retráctiles con distorsión arquitectural y algunos nódulos calcificados de hasta 6 mm. No se observa derrame pleural. Corazón de tamaño normal. Calcificaciones coronarias y porción sinusal de aorta ascendente. Discreto derrame pericárdico. Grandes vasos mediastínicos de trayecto y calibre normal. Placas de ateromas parcialmente calcificadas parietales aórticas y supraaórticas. No se observa linfonodos mediastínicos mayores de 10 mm. Dos adenopatías epipericárdicas derechas de 9 mm. Esqueleto torácico sin lesiones de aspecto agresivo.

Impresión:
Lesión cavitada con componente nodular apicoposterior izquierda de aspecto sospechoso. Se sugiere estudio con PET/CT. Cambios fibrocicatriciales en lóbulo superior izquierdo. Enfisema destructivo avanzado y enfermedad bronquial asociada al hábito tabáquico. Ateromatosis aortocoronaria y supraaórtica. Leve derrame pericárdico. Pequeñas adenopatías epipericárdicas, inespecíficas.